Informe de TC de tórax
Hallazgos: Tráquea y bronquios de calibre normal, permeable. No se han agregado lesiones nodulares pulmonares ni áreas de condensación. Bandas atelectásicas en lóbulo superior derecho y ambas bases pulmonares, sin cambios. No hay evidencias de derrame pleural. Corazón de tamaño normal. Arteria pulmonar de calibre conservado. Aorta de calibre y trayecto normales. Engrosamiento de la pared de la aorta ascendente, de hasta 6 mm con un fino margen hipodenso hacia el interior, sin cambios y que puede corresponder a una periarteritis. Vena cava superior y tronco vasculares supraaórticos calibres conservados. Catéter yugular derecho con extremo distal en vena cava superior. No se han agregado adenopatías mediastínicas ni axilares. Resto sin variación.
Impresión diagnóstica: Control Ca de colon. Examen sin evidencias de compromiso metastásico por su enfermedad. Leve engrosamiento parietal de aorta ascendente que puede corresponder a una periarteritis, sin variaciones.